INFORME DE TC DE TÓRAX
ANTECEDENTES CLÍNICOS: Control cáncer testicular derecho operado en quimioterapia, seminoma. Se cuenta con informe de tomografía del enero de 2018.
DESCRIPCIÓN DE HALLAZGOS: Vía aérea principal permeable. No se observa focos de condensación ni nódulos pulmonares mayores de 5 mm. No se observa derrame pleural. Superficie pleural lisa. Grandes vasos mediastínicos permeables y de calibre normal. Corazón de tamaño normal. No se observa derrame pericárdico. Linfonodos hiliares y mediastínicos de tamaño normal. Esqueleto torácico sin lesiones infiltrativas.
IMPRESIÓN DIAGNÓSTICA: Sin evidencias de diseminación secundaria.